Hallazgos:
Se compara con TAC previo del 02.11.2009. La mayoría de los nódulos preexistentes han disminuido de tamaño y algunos presentan involución quistica. No han aparecido nuevos nódulos. La lesión más grande ubicada en el segmento anterior ha reducido aun mas su componente sólido deviniendo en lesión quistica de pared más fina. El árbol tráqueo bronquial principal se observa permeable. No observo linfonodos mediastinicos aumentados de tamaño. El tejido timico remanente ha disminuido de tamaño en relación a control previo. Corazón de tamaño normal. No observo derrame pericárdico.

Impresión:
Control de Ca de colon, con reducción de tamaño de la mayoría de los nódulos pulmonares y estabilidad de los restantes.